Hallazgos:
Árbol traqueo-bronquial principal permeable. Masa pulmonar en segmento apical y anterior del lóbulo superior derecho, sólida, de bordes espiculados, con borde anterior contactando la pleura y engrosandola, e invadiendo los vasos de los segmentos comprometidos. Mide 48 x 26 mm en sus ejes anteroposterior y transversal, sin cambios significativos respecto a estudio previo. Bandas atelectásicas adyacentes a la masa pulmonar y engrosamiento septal de aspecto nodular en el mismo lóbulo y en el LSI. Los nódulos pulmonares y pleurales visibles no presentan cambios. Superficies pleurales irregulares, en algunas áreas de aspecto nodular, especialmente a derecha secundario a pleurodesis. No se observa derrame pleural ni pericárdico. Corazón de tamaño normal. Calcificaciones en válvula aórtica. Grandes vasos mediastínicos de calibre y trayecto conservado. No se observan linfonodos mediastínicos aumentados de tamaño. Lesiones óseas escleróticas descritas en C7. T1, T2 y T6, sin cambios respecto a estudio previo.

Impresión:
Masa pulmonar en LSD, con invasión pleural, de similar tamaño respecto a estudio previo. Nódulos pulmonares y cambios post-pleurodesis derecha sin cambios significativos. Engrosamiento septal nodular, sugerente de linfangitis carcinomatosa sin variaciones. Lesiones óseas escleróticas, sin cambios.